Tomografía computada de tórax
Descripción de hallazgos: Árbol traqueo-bronquial principal permeable. Bronquiectasias cilíndricas y varicosas en lóbulo inferior derecho y, en menor medida, en la língula. Bandas pleuroparenquimatosas retráctiles con predominio en tercios medio e inferior de los campos pulmonares. Atelectasia del lóbulo medio, el que presenta también bronquiectasias y nuevos nódulos calcificados. Dos opacidades nodulares alargadas de 14 mm en apicoposterior del lóbulo superior izquierdo (imagen 50) y otra de 9 mm (imagen 158) parcialmente calcificada, de bordes espiculados en segmento superior de LII. Nódulos calcificados bilaterales de distribución aleatoria y predominio en el lóbulo inferior derecho. No se observa imágenes de condensación. El parénquima pulmonar presenta zonas de atenuación en mosaico, con marcada disminución de las estructuras vasculares en las áreas de menor densidad, especialmente en lóbulo superior izquierdo y lóbulo inferior derecho. Pericardio sin alteraciones. Corazón de tamaño normal. Grandes vasos mediastínicos de trayecto y calibre normales. La rama de la arteria pulmonar del lóbulo inferior derecho es muy pequeña y hay algunas colaterales de de la aorta descendente proximal para dicho lóbulo. Linfonodo hiliar derecho calcificado. No se observa linfonodos mediastínicos ni axilares aumentados de tamaño. Esqueleto torácico sin lesiones traumáticas ni infiltrativas evidentes. Hernia hiatal por deslizamiento.
Impresión: Bronquiectasias bilaterales, de predominio a derecha, cambios de aspecto secuelar pleuroparenquimatosos y signos de bronquiolitis constrictiva. Atelectasia del lóbulo medio. Sin evidencia de diseminación secundaria.